Tomografía computada de tórax
Hallazgos: Persiste la lesión cavitada en segmento anterior del lóbulo superior izquierdo, la cual ha aumentado levemente de tamaño, mide 34 x 25 mm en sus diámetros axiales máximos. En control actual ha aumentado el broncograma aéreo, identificando un bronquio subsegmentario que impresiona comunicarse a la lesión. También se observa leve mayor engrosamiento de su pared y persisten algunas áreas de menor densidad en su espesor. Asocia leve engrosamiento pleural adyacente que no ha variado significativamente. Tráquea y bronquios principales permeables. Persiste banda atelectásica lingular y en lóbulo inferior izquierdo sin cambios. Resolución del derrame pleural izquierdo. No se observa derrame pleural a derecha. Corazón de tamaño normal. Escaso líquido pericárdico sin variación. Grandes vasos mediastínicos de calibre y trayecto normales. No se observan linfonodos mediastínicos mayores 10 mm. Pequeñas linfonodos retropectorales bilaterales, sin variación significativa. Esqueleto torácico sin lesiones destructivas evidentes. Persisten múltiples áreas con solución de continuidad del plano cutáneo de la pared anterior y lateral derecha del tórax y en región axilar derecha. No se identifican colecciones subyacentes asociada en el plano del tejido celular subcutáneo. Se ha instalado catéter venoso subclavio izquierdo con extremo distal en aurícula derecha.
Impresión: Lesión pulmonar cavitada que muestra leve aumento de tamaño y del contenido aéreo respecto a control previo e impresiona comunicada a la vía aérea distal. Mínimo derrame pericárdico sin cambios. Persisten extensas áreas de solución de continuidad cutánea en pared torácica. Resto del estudio sin cambios significativos.